Tomografía computada de tórax

Descripción de hallazgos:
Vía aérea principal permeable. Leve engrosamiento de paredes bronquiales. Leve dilatación bronquial cilíndrica basal bilateral. Opacidades de relleno alveolar periféricas en el segmento posterior del lóbulo superior derecho, peribroncovasculares, de contornos irregulares, con cambios, con broncograma aéreo en su interior. Enfisema pulmonar paraseptal y centrolobulillar en grado moderado. Tenues opacidades en vidrio esmerilado bilaterales. Nódulo central en el LII de 10 mm bien delimitado. Pleura normal. Corazón de tamaño normal. Ateromatosis coronaria. Stent en segmento proximal de coronaria derecha. Aorta y arteria pulmonar de calibre normal. Ateromatosis aórtica y de vasos supraaórticos. Linfonodos mediastínicos levemente aumentados de tamaño. Cambios por gastrectomía total con esófago-yeyuno anastomosis sin masas. Estructura ósea sin lesiones destructivas o infiltrativas.

Impresión:
Foco de condensación en lóbulo superior derecho, posiblemente de naturaleza infecciosa. Enfisema pulmonar leve a moderado. Signos de bronquiolitis respiratoria. Nódulo pulmonar izquierdo de naturaleza indeterminada. Aterosclerosis aórtica y coronaria. Se sugiere controlar en 6-8 semanas